TC de tórax

Hallazgos:
Árbol traqueo- bronquial principal permeable. No se observa focos de condensación ni nódulos sospechosos. Pequeño nódulo calcificado de 2 mm en el lóbulo superior derecho, benigno. Superficies pleurales y pericardio sin alteraciones. Corazón de tamaño normal. Grandes vasos mediastínicos de trayecto y calibre normal. Adenopatías mediastínicas paraesofágicas bilaterales de hasta 15 mm. No se observa adenopatías hiliares. Esqueleto torácico sin lesiones traumáticas ni destructivas. Nódulo tiroideo izquierdo, parcialmente calcificado de 10 mm. Pequeña hernia hiatal por deslizamiento.

Impresión:
Adenopatías mediastínicas paraesofágicas, inespecíficas. Nódulo tiroideo izquierdo. Pequeña hernia hiatal.